Tomografía computada de tórax
Descripción de hallazgos: Tráquea y bronquios principales permeables, de calibre conservado. Enfisema centro lobulillar y paraseptal de predominio en ambos lóbulos superiores Extenso patrón en panal de abeja bibasal, asociado bronquiectasias y bronquioloectasias. No observo imágenes de condensación. Se identifica un nódulo de aspecto sólido en el segmento superior del lóbulo inferior izquierdo, que mide 2 mm. No se observa derrame pleural. Placas pleurales calcificadas. La aorta ascendente mide 22 mm y la aorta descendente mide 23 mm. El tronco de la arteria pulmonar mide 25 mm. Corazón levemente aumentado de tamaño. Pericardio sin alteraciones. Linfonodos mediastínicos, hiliares y parietales normales.
Impresión diagnóstica: Enfermedad pulmonar intersticial difusa, con elementos de fibrosis pulmonar tipo UIP. Enfisema pulmonar. Nódulo pulmonar en el lóbulo inferior izquierdo sin cambios. Cardiomegalia.